Informe de TC de tórax

Hallazgos:
Vía aérea principal permeable. No se observa focos de condensación. Bandas parenquimatosas bibasales. Cisura accesoria incompleta en el lóbulo superior derecho. No se observa nódulos sospechosos. Imágenes aisladas enfisema centrolobulillar. Grandes vasos mediastínicos de calibre conservado. Extensas calcificaciones parietales aórticas y en arterias coronarias. No hay compromiso ateromatoso de la aorta ascendente, sí existe placas en la raíz aórtica. Dilatación de la aorta descendente infrarrenal hasta 29 mm. Como variante anatómica, la vena renal izquierda tiene curso retroaórtico. Corazón de tamaño conservado. No se observa derrame pericárdico. Linfonodos mediastínicos de tamaño normal. Pequeñas hernias diafragmáticas posteriores y anterior con contenido adiposo. Acuñamiento cuerpo vertebral de L2. Secuelas de fracturas costales anteriores derechas.

Impresión:
Ateromatosis aortocoronaria.